Hallazgos: Se obtiene una adecuada opacificación de la arteria pulmonar y sus ramas. No se observan imágenes endoluminales sugerentes de trombos en sus ramas. Tronco de la arteria pulmonar de calibre normal (2.5 cm). Vía aérea principal permeable. Parénquima pulmonar sin nódulos ni signos de condensación. No se observa derrame pleural. Grandes vasos mediastínicos de calibre y trayecto habitual. No se observan linfonodos mediastínicos mayores a 10 mm. Corazón de tamaño normal. No se observa derrame pericárdico.
Impresión: Examen negativo para TEP. Resto del examen sin hallazgos de significado patológico.